Informe de TC de tórax
Hallazgos: Examen técnicamente suficiente con buena opacificación de la arteria pulmonar y sus ramas principales. Artefacto de movimiento que limita parcialmente el estudio. En estas condiciones no se observa defectos de llenado sugerentes de trombos. Tronco de la arteria pulmonar mide 28 mm. Reflujo a venas hepáticas. Aorta de calibre normal con placas calcificadas parietales. Severa cardiomegalia de predominio biauricular. Marcapasos prepectoral izquierdo con electrodo continuo con extremo distal en VD. Pericardio fino. Derrame pleural leve a moderado derecho. No se observa adenopatías mediastínicas. Vía aérea principal permeable. Engrosamiento septal liso bilateral de predominio apical y opacidades en vidrio esmerilado centrales y en aspecto declive de ambos campos pulmonares. Atelectasia parcial pasiva del LID y subsegmentarias basales izquierdas. No se observa lesiones óseas de aspecto agresivo. Cambios degenerativos de la columna cérvico-dorsal con fracturas por insuficiencia de plataformas superiores de T11 y T12.
Impresión: Sin evidencia de tromboembolismo pulmonar. Severa cardiomegalia asociada a signos de congestión intersticial y leve - moderado derrame pleural derecho. Ateromatosis aórtica.